TC de tórax
Descripción de hallazgos: Árbol tráqueo-bronquial simétrico con morfología izquierda y leve disminución del calibre del bronquio fuente izquierdo. Atelectasias subsegmentarias en lóbulos inferiores y medio. No se identifican focos de condensación ni nódulos pulmonares mayores de 4 mm. No se observa derrame pleural. No se observa linfonodos mediastínicos aumentados de tamaño. Aorta y vena pulmonar de calibre normal. No se identifica signos de tromboembolismo pulmonar en las ramas centrales. Vena cava superior izquierda persistente Corazón de tamaño normal. Esqueleto torácico sin lesiones focales evidentes.
Impresión diagnóstica: Isomerismo izquierdo. Leve disminución del calibre del bronquio fuente izquierdo.